Hallazgos: Árbol traqueo -bronquial principal permeable. Persiste ascenso del hemidiafragma derecho, con atelectasia de gran parte de lóbulos medio e inferior derecho. Bandas atelectásicas en língula. Nódulos pulmonares en lóbulo inferior izquierdo, sin cambios significativos de tamaño (imágenes 190, 191, 195). No han aparecido otros nódulos pulmonares. No se observa derrame pleural ni pericárdico. Corazón de tamaño normal. Calcificaciones en el plano valvular mitral y aórtico. Venas yugulares internas disminuidas de calibre, compatible con trombosis crónica. El resto de los grandes vasos mediastínicos mantienen calibre conservado. Ateromatosis calcificada aortocoronaria y de vasos supraaórticos. Colaterales venosas en pared torácica. Algunos linfonodos mediastínicos, menores de 10 mm. Sin cambios la adenopatía prevascular derecha de 9 mm. Esqueleto torácico sin lesiones traumáticas ni infiltrativas. Reservorio de quimioterapia en región pectoral derecha con extremo distal del catéter en vena cava superior.
Impresión: Control de CA de colon, sin evidencias diseminación torácica. Pequeños nódulos pulmonares izquierdos, sin cambios. Adenopatía prevascular derecha inespecífica, sin cambios. Atelectasia del lóbulo medio e inferior derecho, sin variaciones significativas. Signos de trombosis crónica de venas yugulares internas. Ateromatosis aortocoronaria y de vasos supraaórticos.